INFORME DE TC DE TÓRAX
HALLAZGOS: Adecuado contraste de arteria pulmonar y ramas segmentarias. No se observan defectos de llene sugerentes de trombos. Arteria pulmonar de calibre normal, mide 26 mm en el tronco. Cámaras cardiacas algo aumentadas de tamaño, con relación VD/VI menor a 1. Válvula protésica aórtica. Aorta permeable y de calibre normal en sus segmentos evaluados, sin áreas espontáneamente densas, con placas de ateroma parcialmente calcificadas parietales y en troncos principales. Como variante anatómica, la arteria esplénica nace de la aorta, en su aspecto anterolateral izquierdo, inmediatamente caudal a la emergencia del tronco celíaco. Venas cava superior e inferior, hepáticas, porta y mesentéricas permeables. Árbol tráqueo-bronquial principal permeable. Focos de condensación bibasales mayor a derecha y derrame pleural laminar izquierdo. No se observa neumotórax ni linfonodos mayores de 10 mm. Porciones visibles del abdomen sin alteraciones. Suturas metálicas de esternotomía continuas.
IMPRESIÓN DIAGNÓSTICA: Examen sin evidencias de tromboembolismo pulmonar. Ateromatosis cálcica aórtica y de ramas principales. Focos de condensación bibasales. Derrame pleural laminar izquierdo. Leve cardiomegalia.